Informe de TC de tórax
Hallazgos: Traquea y bronquios principales permeables. Pulmones bien insuflados, sin imágenes de consolidación o nódulos. Superficies pleurales normales. No hay derrame pericárdico. Corazón de tamaño normal. Calcificación severa de los vasos coronarios, especialmente el tronco izquierdo y la arteria descendente anterior. La aorta torácica no presenta calcificaciones en su segmento ascendente, hay una mínima calcificación del arco, sin calcificaciones de la aorta descendente. No se observa contacto directo de las estructuras cardiovasculares mayores a la pared posterior del esternón. Tiroides aumentada de tamaño. Alteración difusa de la densidad ósea, que puede estar en contexto de nefropatía crónica.
Impresión: Ateromatosis calcificada coronaria.